Hallazgos:
Tráquea y bronquios principales permeables. En el parénquima pulmonar se advierte varias opacidades nodulares de forma aplanada con un diámetro inferior a los 4 mm, presentes en el segmento anterior del lóbulo superior izquierdo, segmento superior del lóbulo inferior derecho, en segmento medial del lóbulo medio y una opacidad periférica de amplia base pleural en el segmento basal posterior del lóbulo inferior izquierdo, de 3 mm. Dos nódulos densamente calcificados, inferiores de 3 mm en el lóbulo inferior izquierdo. No observo derrame pleural. No observo adenopatías mediastínicas. Estructuras vasculares del mediastino y corazón de calibre normal. No observo derrame pericárdico.

Impresión:
Pequeñas opacidades nodulares pulmonares, de aspecto más probablemente benigno. Dos pequeños granulomas calcificados en lóbulo inferior izquierdo.